TOMOGRAFÍA COMPUTADA DE TÓRAX
HALLAZGOS: Vía área principal permeable. Bronquiectasias cilíndricas escasas del lóbulo medio y lóbulo inferior izquierdo. Discretas opacidades nodulares basales izquierdas, puede corresponder a impactaciones mucosas. No se observan focos de condensación ni nódulos sospechosos. Superficies pleurales lisas. No se observa derrame pleural. Corazón de tamaño normal. Grandes vasos del mediastino de calibre normal, permeables. Linfonodos mediastínicos de tamaño normal. Esqueleto torácico sin alteraciones significativas.
IMPRESIÓN: Bronquiectasias aisladas en lóbulos medio e inferior izquierdo. Discretas impactaciones mucosas basales izquierdas.